Hallazgos: Traquea y bronquios principales permeables. Grandes vasos mediastínicos de trayecto y calibre normal. Pequeño nodulo paracisural de 3 mm en el segmento superior del lóbulo inferior izquierdo, compatibles con linfonodo intrapulmonar. No se observa derrame pleural. No se observa linfonodos mediastínicos aumentados de tamaño. Tejido timico remanente en mediastino anterior Corazón de tamaño normal.
Impresión: Examen sin hallazgos sugerentes de diseminación intratorácica de su enfermedad de base. .